INFORME DE TC DE TÓRAX

HALLAZGOS:
Vía aérea principal permeable. Avanzado enfisema paraseptal y centroacinar. Extensa condensacion en el LSD. Áreas de atenuación en vidrio esmerilado en ambos lóbulos inferiores y segmento apicoposterior del LSI, asociado en los lobulos inferiores a grandes formaciones quisticas de paredes engrosadas, de distintos tamaños, de distribución periférica con algunas extensiones centrales. Dos nódulos sólidos de 7 mm, uno en el segmento superior del lóbulo inferior izquierdo (imagen 200), y el otro en el segmento basal anterior del lóbulo inferior derecho (imagen 244). Nódulos sólidos de 4 y 5 mm en el segmento basal anteromedial del lóbulo inferior izquierdo (imágenes 233 y 246). Bandas atelectásicas subsegmentarias basales bilaterales. Derrame pleural laminar bilateral. Tronco de la arteria pulmonar dilatado (34 mm). Aorta con pequeño aneurisma sacular de 18 mm en el arco. Hacia distal el arco aórtico mide 29 mm. Ateromatosis aórtica y de vasos supraaórticos. Menor calibre de la vena yugular interna izquierda. Corazón levemente aumentado de tamaño. No se observa derrame pericárdico. Ateromatosis coronaria. Adenopatías paratraqueales inferiores bilaterales de hasta 12 mm. Linfonodos subcarinales e hiliar derecho calcificados de hasta 12 mm. Vesícula biliar con contenido hiperdenso y cálculos de hasta 16 mm. Nódulo suprarrenal izquierdo de 12 mm y 6 UH, compatible con adenoma Divertículos de colon no complicados, sin cambios.

IMPRESIÓN:
Foco de condensacion del LSD compatible con neumonia. Las areas de atenuacion en vidrio esmerilado de los lobulos inferiores pueden corresponder tambien a neumonia o bien a enfermedad pulmonar asociada a tabaco. Las grandes formaciones quisticas no enfisematosas asociadas en los lobulos inferiores, sugieren enfermedad pulmonar con fibrosis intersticial asociada a tabaco (SRIF). Por el tamaño de las formaciones quisticas, su forma irregular y distintos tamaños, no impresiona corresponder a panal tipo UIP. Extenso enfisema pulmonar. Nódulos pulmonares bilaterales, indeterminados. Dilatación de la arteria pulmonar.